Tomografía computada de tórax

Hallazgos:
Árbol tráqueo-bronquial principal permeables. Paredes bronquiales finas. Remisión prácticamente completa del compromiso inflamatorio infeccioso del LID. No se observa nódulos pulmonares. Grandes vasos mediastínicos de trayecto y calibre conservados. Ateromatosis aorto coronaria y de los vasos supraaórticos. No se observan linfonodos mediastínicos aumentados de tamaño. Nodulos tiroideos sin cambios. Reservorio de quimioterapia sobreproyectado en el músculo pectoral mayor derecho con extremo distal de catéter en vena cava superior.

Impresión:
Control Ca de colon, sin imágenes sugerentes de diseminación intratorácica. Remisión de compromiso inflamatorio infeccioso descrito en examen previo.